Tomografía computada de tórax

Hallazgos:
Árbol tráqueo bronquial principal permeable. No se observan focos de condensación. Pequeños nódulos pulmonares bilaterales, el mayor a derecha en segmento basal anterior del lóbulo inferior derecho mide 3 mm. Corazón de tamaño normal. No observo derrame pericárdico. Grandes vasos mediastínicos de calibre y trayecto normales. Ateromatosis aorto-coronaria calcificada No observo engrosamiento ni derrame pleural. No observo linfonodos mediastínicos ni hiliares aumentados de tamaño. No se observa nódulos en el mediastino superior. Esteatosis hepática difusa. Pequeña hernia hiatal por deslizamiento.

Impresión diagnóstica:
Nódulos pulmonares bilaterales, de naturaleza indeterminada. Ateromatosis aortocoronaria. Pequeña hernia hiatal. Esteatosis hepática.